Descripción de hallazgos: Árbol tráqueo-bronquial principal permeable. Grandes vasos mediastínicos de trayecto y calibre normal. Tronco de arteria pulmonar de calibre normal, mide 26mm. Pulmones bien insuflados, sin imágenes de condensación ni nódulos. No se observa derrame pleural. Corazón de tamaño normal. Discreto engrosamiento pericárdico anterior. Nódulo tiroídeo derecho de 19 x 10 mm, heterogéneo.
Impresión diagnóstica: Discreto engrosamiento pericardico. Nódulo tiroídeos derecho que se sugiere estudiar en forma dirigida.